Tomografía computada de tórax

Descripción de hallazgos:
Árbol traqueobronquial principal permeable. Bronquiectasias cilíndricas bilaterales. Pequeños nódulos pulmonares sólidos bilaterales no mayores a 5 mm, algunos de ellos con características de linfonodo intrapulmonar, Atelectásicas subsegmentarias bibasales y en el lóbulo medio. Engrosamiento pleural apical bilateral con calcificaciones superficiales. Mínimo derrame pleural izquierdo. Corazón de tamaño conservado. No se identifica derrame pericardico. Grandes vasos mediastínicos de trayecto conservado. El tronco de la arteria pulmonar mide 30 mm. Placas de ateroma calcificadas de aorta torácica, vasos supraaórticos y arterias coronarias. Stent coronario en arteria descendente anterior. Linfonodos mediastínicos de tamaño normal. Linfonodos hiliares de hasta 9 mm, algunos con calcificaciones puntiformes. Nódulo tiroideo del istmo, de 22 mm con calcificaciones. En el lóbulo derecho se identifican otros dos nódulos hipodensos, de hasta 7 mm.

Impresión diagnóstica:
Nódulos pulmonares sólidos bilaterales, de naturaleza indeterminada. Mínimo derrame pleural izquierdo. Engrosamiento pleural biapical. Bronquiectasias cilíndricas bilaterales. Nódulos tiroídeos. Ateromatosis calcificada de aorta torácica, vasos supraaórticos y arterias coronarias.